Descripción de hallazgos: Pulmones poco insuflados y con artefacto de movimiento hacia las bases. Vía aérea principal permeable, con algunas secreciones traqueales. Disminución del engrosamiento bronquial en lóbulos inferiores, particularmente del lóbulo inferior izquierdo. También las densidades centrolobulillares del LII casi se han resuelto. Ha disminuido el patrón de atenuación inhomogéneo pulmonar, persistiendo algunas áreas de atenuación en vidrio esmerilado. Mínimo derrame pleural laminar bilateral. Corazón y vasos del mediastino sin cambios. No se observa neumomediastino y ha disminuido el enfisema de partes blandas cervical bajo y pectoral observado en este estudio. Persisten el leve aumento de atenuación del celular subcutáneo de la región sobre supreclavicular izquierda, que no ha variado y no muestra colecciones. Linfonodos mediastínicos menores de 10 mm. Sonda enteral avanzada al abdomen. Catéteres derechos con extremos distales en vena cava superior. El resto del examen sin cambios significativos.
Impresión diagnóstica: Resolución significativa de las opacidades centrolobulillares del LII. No se observa neumomediastino ni nuevas colecciones. Derrame pleural laminar bilateral. Resto sin nuevos hallazgos.